Informe de TC de tórax
Descripción de hallazgos: Tráquea y bronquios principales permeables. No se observa foco de condensación pulmonar. Nódulos pulmonares bilaterales, ya presentes en estudio previo, estables en tamaño. No han aparecido nuevos nódulos pulmonares. Superficie pleural sin alteraciones. Leve ascenso diafragmático izquierdo. Corazón de tamaño normal. Pericardio fino. Calcificaciones parietales en coronaria izquierda. Grandes vasos mediastínicos de calibre y trayecto normales. Calcificación puntiforme parietal aortica. No se observan linfonodos aumentados de tamaño. No se observa lesiones infiltrativas ni traumáticas óseas. Algunas imágenes sugerentes de cambios degenerativos en columna dorsal.
Impresión: Nódulos pulmonares bilaterales, estables con respecto a estudio previo. Ateromatosis coronaria calcificada.